Descripción de hallazgos: Árbol traqueo bronquial principal permeable. Se observan opacidades basales posteriores de aspecto atelectásico. Pequeño nódulo triangular de 3 mm en la periferia del segmento lateral del lóbulo medio. Se observa un pequeño nódulo calcificado de 4 mm, en el segmento basal lateral del lóbulo inferior derecho, sin significado patológico. No se evidencia neumotórax ni derrame pleural. Grandes vasos mediastínicos de calibre y trayecto conservado. Se evidencia múltiples placas de ateroma calcificado a nivel aórtico, como también a nivel del anillo valvular aórtico. Cámaras cardíacas impresionan de adecuada amplitud. No se evidencian adenopatías mediastínicas.
Impresión: Nódulo pulmonar derecho con aspecto sugerente de naturaleza benigna. Atelectasias posteriores y basales subsegmentarias. Ateromatosis cálcica aórtica. Calcificación del anillo valvular aórtico.